Tomografía computada de tórax
Hallazgos: Tráquea y bronquios principales de calibre normal, permeables. No se identifican imágenes de condensación. Opacidad nodular de 8mm en lóbulo inferior izquierdo adosada a la cisura (imagen 241) de morfología poligonal y otra pericisural de 5mm de similares características en língula (imagen 301), con el aspecto de linfonodos intrapulmonares. Pequeños nódulos de 3 mm en lóbulo superior derecho (imagen 201) e izquierdo (imagen 93). Tenues opacidades lineales reticulares y en vidrio esmerilado subpleurales y bilateral en el aspecto posterior de ambos lóbulos inferiores, aunque también escasos y en menor cuantía en el aspecto anterolateral de ambos lóbulos superiores. Banda parenquimatosa atelectásica en lóbulo medio. Superficies pleurales y pericardio sin alteraciones. Corazón de tamaño normal. Grandes vasos mediastínicos de calibre normal. Placas calcificadas en cayado de la aorta. No se identifican adenopatías mediastínicas ni axilares. Esqueleto torácico sin lesión de aspecto infiltrativo ni destructivo evidentes. Lesión en cuerpo vertebral de T11, con el aspecto de un hemangioma. Leves cambios degenerativos de la columna dorsal.
Impresión: Pequeños nódulos pulmonares de naturaleza indeterminada. Opacidades lineales reticulares y en vidrio esmerilado subpleural inespecífico, que si bien pueden ser por decúbito, se sugiere controlar. Ateromatosis aórtica.